Informe de TC de tórax

Descripción de hallazgos:
Tráquea y bronquios permeables. No se observan focos de condensación o nódulos sospechosos. Linfonodo en la cisura mayor derecha. Superficies pleurales sin engrosamientos o derrame. Aorta torácica y arteria pulmonar de calibre conservado. Placas de ateroma en la pared aórtica. Corazón de tamaño normal. No se observan adenopatías hiliares o mediastínicas. Estructura ósea sin lesiones destructivas o infiltrativas.

Impresión:
Examen sin hallazgos sugerentes de diseminación en el tórax.